Informe de TC de tórax
Hallazgos: Se obtiene adecuada opacificación de la arteria pulmonar y sus ramas principales. Pequeño defecto de llene focal en una rama subsegmentaria del segmento basal posterior del lóbulo inferior derecho, no asociado a dilatación y con paso distal de contraste, que puede corresponder a un pequeño trombo. Corazón con signos de crecimiento de cavidades izquierdas. Relación VD / VI menor de 1. Pericardio fino, sin derrame. Calcificaciones en vasos coronarios. Tronco de la arteria pulmonar dilatado, mide 33 mm. Aorta torácica de calibre conservado, con finas placas calcificadas en el arco y aorta descendente. Troncos supraaórticos elongados, con algunas calcificaciones. Linfonodos mediastínicos menores de 10 mm. Hipo insuflación pulmonar. Vía aérea central principal permeable. Engrosamiento septal liso, del plano cisural y del intersticio peribroncovascular, asociado a opacidades en vidrio esmerilado e imágenes de condensación de predominio central. El foco de condensación de mayor tamaño se ubica en el lóbulo superior derecho en situación perihiliar. Derrame pleural bilateral con densidad líquida, de leve cuantía a izquierda y moderado a derecha, este último con componente intracisural. No identifico hallazgos categóricos de loculación. Atelectasia subsegmentarias bilaterales mayores en lóbulos inferiores asociadas al derrame. Linfonodos mediastínicos menores de 10 mm. Esqueleto torácico sin lesiones agresivas evidentes. Cambios degenerativos en columna y articulaciones esternales y glenohumerales.
Impresión diagnóstica: Imagen sugerente de tromboembolismo pulmonar de una rama subsegmentaria del lóbulo inferior derecho, de temporalidad indeterminada, sin signos de sobrecarga ventricular derecha. Signos de edema pulmonar. Las opacidades pulmonares bilaterales también impresionan de origen congestivo como primera posibilidad. Derrame pleural bilateral, siendo al menos moderado a derecha. Crecimiento de cavidades cardíacas izquierdas. Dilatación del tronco de la arteria pulmonar. Ateromatosis aórtica y coronaria.